Tomografía computada de tórax
Antecedentes: Control.
Descripción de hallazgos: Árbol traqueobronquial principal permeable. No se identifica focos de condensación ni nódulos sospechosos. Superficies pleurales y pericárdicas sin alteraciones. Grandes vasos mediastínicos de trayecto y calibre normal. No se identifica adenopatías mediastínicas ni hiliares. Corazón tamaño normal. El estudio con ventana ósea no muestra lesiones torácicas traumáticas ni destructivas. Calcificación del ligamento longitudinal anterior vertebral y fusión del aspecto anterior de los cuerpos vertebrales de T2 a T11 sugerente de hiperostosis esquelética difusa idiopática (DISH).
Impresión: Sin hallazgos significativos.